TC de tórax

Hallazgos:
Árbol tráqueo-bronquial principal permeable. Grandes vasos mediastínicos de trayecto y calibre normal. Aterosclerosis aórtica y coronaria. Pulmones bien insuflados, sin imágenes de condensación. Hacia la periferia del segmento apical del lóbulo superior derecho se identifica lesión ovalada, bien definida, hipodensa, de 40 x 33 mm, en el eje axial, que contacta la pleura, sin cambios. No se observa derrame pleural. No se observa linfonodos mediastínicos aumentados de tamaño. Corazón de tamaño normal. Nódulo suprarrenal derecho de 22 mm, de -5 UH en fase sin contraste.

Impresión:
Lesión quística apical derecha, sin cambios respecto a estudio previo. Nódulo suprarrenal derecho compatible con un adenoma.